TC de tórax
Descripción de hallazgos: Tráquea y bronquios principales permeables. Bronquiectasias cilíndricas del lóbulo superior derecho y, en menor medida, de lóbulo medio y lóbulos inferiores, algunas con tapones mucosos en su lumen. En el lóbulo superior izquierdo se identifica una masa de 33 x 19 mm, de contornos espiculados que tracciona el parénquima circundante, determinando dilatación bronquial y disminución de volumen de dicho lóbulo. Nódulo de 6 mm calcificado en el segmento apical del lóbulo superior derecho (imagen 49), benigno. Nódulo de 3 mm en el segmento basal lateral del lóbulo inferior derecho (imagen 184). Leve derrame pleural derecho, sin signos de tabicación. Sin derrame pleural izquierdo. No se observa derrame pericárdico. Corazón de tamaño normal. Grandes vasos mediastínicos de calibre y trayecto conservado. Ateromatosis aórtica y de ramas supraaórticas. Linfonodos en cadena mamaria interna izquierda de hasta 5 mm. Linfonodo paratraqueal inferior derecho calcificado. Fracturas costales antiguas bilaterales. Fractura reciente en el arco posterolateral de la octava costilla derecha, asociada a aumento de volumen de las partes blandas y presencia de fragmentos óseos adyacentes. Hígado de contornos nodulares y bordes romos, heterogénea. Calcificaciones gruesas en el lecho vesicular. Adenopatías de hasta 12 mm de diámetro menor en el hilio hepático. Moderada cantidad de líquido libre peritoneal. Lesión hipodensa renal izquierda de 23 mm, que pudiera corresponder a quiste.
Impresión: Masa retráctil del lóbulo superior izquierdo que puede ser de origen neoplásico o cicatricial. Bronquiectasias bilaterales, mayores en el lóbulo superior derecho. Leve derrame pleural derecho. Pequeñas adenopatías en cadena mamaria interna izquierda, inespecífica. Ateromatosis aorto-coronaria y de ramas supraaórticas. Fractura reciente de la octava costilla derecha. Signos de daño hepático crónico con moderada ascitis. Las calcificaciones en el lecho vesicular pueden estar en el contexto de colelitiasis con vesícula escleroatrófica.